TC de tórax
Descripción de hallazgos: Árbol tráqueo-bronquial principal permeable. Alteración difusa de la via aerea caracterizada por engrosamiento de paredes bronquiales, impactacion mucosa, algunas bronquiectasias e irregularidad de lumenes bronquiales en el nivel segmentario. Se observan áreas de opacidad focal en vidrio esmerilado peribronquiales en segmento superior y basal lateral del LII que pueden reflejar impactacion mucosa bronquiolar. Pulmones adecuadamente insuflados. Se observa leve enfisema paraseptal y centrolobular bilateral de predominio periférico y en lóbulos superiores, asociado a engrosamiento intralobulillar en región anterior de ambos lóbulos superiores. Grandes vasos mediastínicos de trayecto y calibre normal. No se observa derrame pleural. Nódulo bien definido, subpleural, de 3,5 mm ubicado en segmento lateral del LM. No se observa linfonodos mediastínicos aumentados de tamaño. Calcificaciones parietales en arco aórtico, aorta torácica descendente, coronaria izquierda y aorta abdominal. Corazón de tamaño normal. Nefrolitiasis bilateral. Se observa lesión hipodensa focal hepática ubicada en lóbulo izquierdo que podría corresponder a un quiste hepático, para mejor caracterización requiere estudio dirigido.
Impresión: Alteración difusa de la vía aérea asociada a mínimo enfisema. Nódulo pulmonar compatible con linfonodo. Ateromatosis aórtica y coronaria. Lesión focal hepática compatible con quiste. Nefrolitiasis.